TOMOGRAFÍA COMPUTADA DE TÓRAX

DESCRIPCIÓN DE HALLAZGOS:
Tráquea y grandes bronquios permeables. Atelectasia cicatricial del lóbulo superior derecho, sin cambios. Persisten numerosos nódulos pulmonares bilaterales de distribución aleatoria compatible con implantes segundarios. Respecto al estudio previo, los nódulos pulmonares elegidos para controlar miden: - Nódulo en lóbulo inferior derecho mide 17 mm versus 20 mm en estudio previo (imagen 248). - Nódulo del lóbulo inferior izquierdo mide 10 mm, versus 14 mm estudio previo (imagen 236). - Nódulo del lóbulo inferior izquierdo mide 8 mm, versus 10 mm estudio previo (imagen 218). El resto de los nódulos se observan también de menor tamaño respecto a control previo, sin demostrarse aparición de nódulos nuevos. Corazón y grandes vasos mediastínicos de calibre y trayecto normal. No se observa adenopatías mediastínicas. Reservorio de quimioterapia en región pectoral derecha, con su extremo distal en vena cava superior. No se observan lesiones óseas de tipo destructivas. Espondilosis dorsal multisegmentaria.

IMPRESIÓN:
Control de Sarcoma etapa IV, con nódulos pulmonares bilaterales compatibles con implantes segundarios, que demuestran disminución en su tamaño respecto a estudio disponible de Agosto de 2016.